TOMOGRAFÍA COMPUTADA DE TÓRAX
DESCRIPCIÓN DE HALLAZGOS: Tráquea y bronquios principales permeables. Escasas secreciones traqueales. Engrosamiento bronquial y bronquiectasias quísticas aisladas en el lóbulo inferior izquierdo. Disminución de calibre en el bronquio para los segmentos basales del LID y el bronquio del segmento superior, asociado a adenopatías mal delimitadas de aspecto neoplásico. La condensación relacionada no presenta cambios. Tres lesiones redondeadas de condensación, subpleurales y excavadas en el segmento lateral del lóbulo medio, presentan realce de su pared, miden hasta 29 mm y no presentan cambios. Nódulos centrolobulillares en la língula asociados a pequeño nódulo excavado de 6 mm, sin cambios. Pequeño foco de condensación en el LII sin cambios. Nódulos sólidos del segmento basal posterior del LII sin cambios. Moderado derrame pleural derecho con signos de loculación, fino realce lineal de la pleura. Atelectasia pasiva del LID sin cambios. Adenopatías hiliares bilaterales con captación irregular del contraste. Hernia diafragmática de contenido adiposo anteromedial, con burbujas de neumoperitoneo en su espesor.